Informe de TC de tórax
Hallazgos: Árbol traqueobronquial principal permeable. Pulmones adecuadamente insuflados, sin imágenes de condensación. Se observan al menos seis nódulos pulmonares sólidos bilaterales, de hasta 4 mm. Superficies pleurales y pericardio sin alteraciones. Corazon de tamaño normal. Grandes vasos mediastinicos de trayecto y calibre normales. No se observan linfonodos mediastinicos aumentados de tamaño. Esqueleto roracico sin alteraciones. IMRESION TOMOGRAFICO. Pequeños nodulos pulmonares bilaterales, de naturaleza indeterminada.